TC de tórax
Hallazgos: Árbol traqueo-bronquial principal permeable. Ascenso del hemidiafragma derecho. No se observan focos de condensación. Cambios post quirúrgicos en el segmento posterior del lóbulo superior derecho. Clips quirúrgicos pleurales, atelectasias y bandas parenquimatosas densas. Nódulos de 4 mm en el segmento lateral del lóbulo medio y de 2 mm en el segmento basal lateral del lóbulo inferior izquierdo, sin cambios significativos en comparación a examen previo. No se observa derrame pleural ni neumotórax. Al comparar con estudio anterior se ha desarrollado un engrosamiento pleural derecho irregular de hasta 8 mm, en algunos cortes nodular, más evidente en la región anterior en relación al lóbulo superior y en la región basal adyacente al diafragma. Este engrosamiento se asocia a adenopatías parietales hasta 10 mm, las más evidentes en el tejido adiposo paracardíaco. Corazón de tamaño normal. Grandes vasos mediastínicos de trayecto y calibre normales, con placas de ateroma calcificadas en la aorta, las ramas supraaórticas y las arterias coronarias. Imagen de aspecto quística hepática, sin cambios en comparación a examen previo. Esqueleto torácico sin lesiones traumáticas ni infiltrativas evidentes.
Impresión: Engrosamiento pleural derecho de aspecto neoplásico, sospechoso de una recidiva de su enfermedad. Adenopatías parietales. Cambios de aspecto post quirúrgico en el lóbulo superior derecho y pequeños nódulos pulmonares sin cambios.. Ateromatosis aórtico, troncos supraaórticos y coronarias.